Hallazgos: Árbol tráqueo bronquial principal permeable. En el lóbulo superior derecho se observa 3 nódulos sólidos, de forma lobulada, de 20, 16 y 14 mm (imágenes 79, 84, 95). En el segmento superior del lóbulo inferior derecho, en situación peribroncovascular, se observa otro nódulo sólido, de forma lobulada, de 20 mm de diámetro (imagen 140). En segmento apico posterior del lóbulo superior izquierdo se observa nódulo de morfología triangular irregular, de 11 mm de diámetro. En segmento lateral del lóbulo inferior izquierdo, adyacente a la pleura, se observa nódulo de 4 mm (imagen 151). Nódulo subpleural de 6 mm en el lóbulo inferior izquierdo (imagen 144). Mínimo enfisema centrolobulillar y paraseptal, principalmente en pulmón izquierdo. Aumento atenuación en vidrio esmerilado y retículo periférico bilateral con algunas bronquiectasias por tracción de las regiones basales asociado a pequeñas calcificaciones no mayores de 2 mm. No se observa panalización. No se observa foco de condensación. No se observa derrame o engrosamiento pleural. Corazón de tamaño normal. Como variante anatómica se observa arteria carótida común izquierda con origen en tronco braquiocefálico derecho. Resto de grandes vasos mediastínicos de calibre y trayecto normales. No se observa linfonodos de tamaño mayor a 10 mm. Esqueleto torácico sin lesiones líticas ni infiltrativas. Hemangiomas intraóseos en cuerpos vertebrales de T4 y T7. Nódulos tiroideos, el mayor de 11 mm, se sugiere estudio dirigido.
Impresión diagnóstica: Múltiples nódulos pulmonares compatibles con metástasis. Enfisema pulmonar. Enfermedad pulmonar intersticial con algunos elementos de fibrosis. La presencia de calcificaciones (osificación pulmonar dendriforme) sugiere una UIP. Nódulos tiroideos.